Tomografía computada de tórax

Hallazgos:
Árbol tráqueo-bronquial principal permeable. Grandes vasos mediastínicos de trayecto y calibre normal, con calcificaciones parietales en aorta torácica y vasos supra aórticos. Pulmones regularmente insuflados, sin nódulos. Derrame pleural bilateral con atelectasia pasiva en ambos lóbulos inferiores. Signos de edema intersticial central y periférico.. Linfonodos pretraqueales y en ventana aorto -pulmonar de hasta 10 mm. de diámetro menor. Corazón aumentado de tamaño, con calcificaciones en arterias coronarias. Calcificaciones y engrosamiento de la válvula aórtica.

Impresión:
Cardiomegalia. Signos de edema pulmonar. Derrame pleural bilateral.